Informe de TC de tórax

Descripción de hallazgos:
Vía aérea principal permeable. Ha aumentado de tamaño el nódulo pulmonar del segmento apicoposterior del lóbulo superior izquierdo (imagen 45), antes medía 2 mm y ahora mide 5 mm. Resto de los nódulos descritos en examen previo sin cambios significativos. No se observa focos de condensación. No se observa derrame pleural. Corazón de tamaño normal. Pericardio sin alteraciones. Vasos mediastínicos de calibre y trayecto conservados, con pequeñas placas de ateroma calcificadas en arco aórtico y troncos supraaórticos. No se observa adenopatías mediastínicas. Bocio difuso. No se observa lesiones óseas infiltrativas.

Impresión:
Pequeño nódulo pulmonar en lóbulo superior izquierdo de mayor tamaño con respecto a estudio previo. Ateromatosis aórtica y de troncos supraaórticos.